Hallazgos: Árbol traqueo-bronquial principal permeable. Nódulos sólidos bilaterales en el parénquima pulmonar, de distribución al azar, homogéneos, sin calcificaciones, el mayor subpleural basal posterior derecho, de 30 mm de diámetro mayor. No se observa imágenes de condensación. No se observa derrame pleural. Pericardio sin alteraciones. Corazón de tamaño normal. Grandes vasos mediastínicos de trayecto y calibre normales. Placas de ateromas calcificadas marginales aórticas y en arterias coronarias. No se observa linfonodos mediastínicos aumentados de tamaño. Foco de enostosis en el aspecto superior del cuerpo vertebral T6. Área de esclerosis mal delimitada en el manubrio esternal, sin destrucción cortical. Nódulos tiroideos a derecha, con calcificaciones periféricas.
Impresión: Nódulos sólidos bilaterales pulmonares compatibles con implantes secundarios. Lesión esclerótica del manubrio esternal de naturaleza indeterminada. Ateromatosis cálcica aorto-coronaria. Nódulos tiroideos.